Tomografía computada de tórax

Antecedentes:
NAC multilobar.

Descripción de hallazgos:
Vía aérea principal permeable. Foco de condensación lingular y de los segmentos basales del lóbulo inferior izquierdo. Escaso aumento atenuación en vidrio esmerilado adyacente. Atelectasia banda en la língula y pérdida volumen del lóbulo inferior izquierdo. No se observan nódulos pulmonares mayores 5 mm de diámetro. Leve derrame pleural izquierdo. Pericardio fino. Corazón de tamaño normal. Grandes vasos mediastínicos de calibre y trayecto normal. Tronco de la arteria pulmonar mide hasta 24 mm de diámetro. No se observan linfonodos mediastínicos aumentados de tamaño. Linfonodo cervical bajo derecho prominente de 8 mm. Esqueleto torácico sin lesiones óseas traumáticas ni destructivas.

Impresión:
Extensa condensación pulmonar izquierda. Leve derrame pleural izquierdo.